Tomografía computada de tórax

Descripción de hallazgos:
Vía aérea principal permeable. No se observa imágenes de condensación. Numerosos quistes pulmonares de distribución al azar, de distinto tamaño, algunos de ubicación subpleural, el mayor de ellos de 55 mm en la língula. Han aumentado de tamaño en relación a tomografía previa de abril 2009. Suturas metálicas y bandas densas parenquimatosas en los lóbulos superiores, de aspecto residual. No se observa derrame pleural. Engrosamiento hiperdenso pleural izquierdo compatible con cambios postpleurodesis. Grandes vasos mediastínicos de trayecto y calibre normales. Corazón de tamaño normal. No se observa linfonodos mediastínicos ni hiliares mayores de 10 mm. Pequeñas imágenes hipodensas tiroideas bilaterales que pueden corresponder a nódulos.

Impresión:
Enfermedad pulmonar quística. Engrosamiento pleural izquierdo compatible con cambios postpleurodesis.